Tomografía computada de tórax
Descripción de hallazgos: Vía aérea principal permeable. No se observa imágenes de condensación. Nódulo pulmonar de 4 mm en el segmento medial del lóbulo medio. No se observa derrame pleural. Grandes vasos mediastínicos de calibre normal, permeables. Corazón de tamaño normal. Linfonodos mediastínicos de tamaño normal.
Impresión diagnóstica: Pequeño nódulo pulmonar del lóbulo medio de naturaleza indeterminada.